TC de tórax

Hallazgos:
Árbol traqueo-bronquial principal permeable. Nódulos sólidos en el segmento superior del lóbulo superior derecho sin cambios significativos de tamaño respecto a examen del 16/10/2014. El nódulo paracisural mide 5,9 mm, y los otros dos nódulos 4,6 y 5 mm respectivamente. Opacidad nodular triangular en lóbulo medio sin cambios, mide hasta 5 mm. Bandas de aspecto atelectásico bibasales. No se observan focos de condensación. No se observa neumotórax ni derrame pleural. Corazón de tamaño normal. Grandes vasos mediastínicos de trayecto y calibre normales. El tronco de la arteria pulmonar mide hasta 25 mm. No se observan linfonodos mediastínicos aumentados de tamaño. Esqueleto torácico sin lesiones.

Impresión:
Nódulos sólidos pulmonares de aspecto indeterminado, sin cambios respecto a examen anterior. Nódulo sólido triangular de LM de aspecto benigno, sin cambios.